HALLAZGOS: Vía aérea principal permeable. Leve engrosamiento bilateral de las paredes bronquiales, que se encuentran calcificadas en forma difusa. No se observa focos de condensación ni nódulos pulmonares sospechosos. Tenue patrón de atenuación en mosaico pulmonar bilateral, con algunas áreas de atrapamiento aéreo, especialmente en los lóbulos inferiores. Pequeño nódulo calcificado en lóbulo inferior izquierdo, benigno. Grandes vasos mediastínicos de calibre conservado. Calcificaciones parietales aórticas y de troncos supraaórticos. Destaca la presencia de una estructura vascular en el hilio pulmonar derecho que describe un trayecto arciforme desde una vena del lóbulo superior, pero que no es posible caracterizar en este estudio no contrastado (imagen 46 serie pulmonar). Corazón aumentado de tamaño, especialmente a expensas de la aurícula izquierda. Prótesis valvulares aórtica y mitral. Calcificaciones coronarias. Calcificación lineal en el pericardio adyacente al ápex cardíaco. Linfonodos mediastínicos de tamaño conservado. Marcapasos pectoral izquierdo con electrodos con extremos en aurícula y ventrículo derechos. Alambres de esternotomía continuos. Nódulo renal derecho hipodenso de 59 mm, posiblemente quiste. Esqueleto torácico sin lesiones destructivas.
IMPRESIÓN: Signos de bronquiolitis constrictiva. Cardiomegalia. Ateromatosis aortocoronaria.